Tomografía computada de tórax

Descripción de hallazgos:
Árbol traqueobronquial principal permeable. Engrosamiento apical izquierdo, opacidades parenquimatosas retráctiles con bronquiectasias por tracción de aspecto cicatricial. Pulmones sin imágenes de condensación, ni nódulos sospechosos. Escasas opacidades peribronquiales en la base hemitórax derecho. Mínimas áreas de enfisema centrolobulillar basal izquierdo. Superficies pleurales y pericárdicas sin alteraciones. Corazón d etamaño normal. Grandes vasos mediastínicos de calibre y trayecto normal. No se observan linfonodos mediastínicos mayores a 10 mm. Esqueleto torácico sin lesiones traumáticas ni infiltrativas evidentes.

Impresión:
Mínimo enfisema pulmonar. Lesion apical izquierda de aspecto cicatricial, compatible con diagnóstico de referencia. Opacidad peribronquiales en la base hemitórax derecho, posiblemente inflamatorias.